TC de tórax
Hallazgos: Vía aérea principal permeable. No hay focos de condensación. Compromiso pulmonar difuso, caracterizado por opacidades en vidrio esmerilado bilaterales, de distribución en parche y predominio en la regiones centrales de los lóbulos superiores, lóbulo medio y los lóbulos inferiores, respetando los senos costofrénicos, conteniendo un patrón de atenuación en mosaico, asociadas a finas densidades reticulares subpleurales anteriores en los lóbulos superiores y algunas bronquiectasias y bronquiolectasias por tracción de distribución central. No se observa panalización. En adquisiciones en espiración, se observa acentuación del mosaico, con mejor definición de las áreas hipodensas, lo que sugiere atrapamiento aéreo. Nódulos y micronódulos centrolobulillares en los lóbulos superiores, de predominio periférico, algunos cavitados en el lóbulo superior derecho. Nódulos pulmonares sólidos bilaterales, los mayores de 8 mm (imágenes 80, 81, 94, 110, 58 y 63). Mínimo enfisema paraseptal y centrolobulillar. No se observa derrame ni engrosamientos pleurales. Corazón de tamaño normal.Ateromatosis coronaria calcificada. Grandes vasos mediastínicos de calibre normal. Ateromatosis aórtica calcificada. No se identifican adenopatías mediastínicas. Espondilosis, discopatía degenerativa y artrosis facetaría multisegmentarias. No se identifican lesiones óseas destructivas. Calcificaciones gruesas tiroideas.
Impresión: Enfermedad pulmonar difusa con escasos elementos de fibrosis, inconsistente con UIP. Entre los diagnósticos diferenciales considerar neumonitis por hipersensibilidad y colagenopatía. Enfisema pulmonar leve y algunos signos de bronquiolitis respiratoria. Nódulos pulmonares bilaterales de naturaleza indeterminada. Ateromatosis aorto-coronaria calcificada.